TOMOGRAFÍA COMPUTADA DE TÓRAX

HALLAZGOS:
Vía aérea principal permeable. No se observa imágenes de condensación. Múltiples nódulos pulmonares bilaterales, algunos con broncograma aéreo, los mayores ubicados en el lóbulo medio de 9 mm y en el segmento dorsal lateral del lóbulo inferior izquierdo de 8 mm, que no han variado significativamente de tamaño respecto a examen previo. No se observa derrame pleural ni neumotórax. Grandes vasos mediastínicos de trayecto y calibre normales. Corazón de tamaño normal. Linfonodos mediastínicos de tamaño normal.

IMPRESIÓN DIAGNÓSTICA:
Nódulos pulmonares bilaterales de naturaleza indeterminada, estables en tamaño.